Informe de TC de tórax
Hallazgos: Disminución del derrame pleural bilateral, actualmente laminar. También ha disminuido la atelectasia del lóbulo inferior izquierdo y en el lóbulo inferior derecho actualmente son subsegmentarias. No han aparecido focos de condensación. Se han resuelto los focos de vidrio esmerilado del lóbulo superior derecho. No son visibles los nódulos pulmonares del lóbulo inferior derecho y el nódulo del segmento anterior del lóbulo superior izquierdo ha disminuido de tamaño de 10 a 5 mm. No hay representación de la vena yugular interna izquierda, posiblemente secuela de trombosis. Corazón y vasos del mediastino sin cambios. No se observa adenopatías. Se ha retirado uno de los catéteres centrales izquierdos. Drenaje multipropósito sobreproyectado en el espacio pleural lateral basal izquierdo. Resto del examen sin cambios significativos.